Tomografía computada de tórax
Hallazgos: Tráquea y bronquios principales permeables, de calibre conservado. Engrosamiento de las paredes bronquiales difusos, pero más evidente en el lóbulo inferior derecho, donde existe algunos bronquios segmentarios obliterados y otros con signos de impactación mucosa. La densidad del parénquima pulmonar es no homogénea con extensas áreas de disminución de la densidad y la vascularización, bilaterales. Escasas zonas de enfisema centro lobulillar. Corazón y vasos del mediastino de calibre y configuración normal. El tronco de la arteria pulmonar tiene un calibre de 22 mm. Corazón de tamaño normal, calcificaciones en el plano de la válvula mitral. Adenopatías paratraqueales inferiores y prevascular. No observo derrame pleural ni pericardico. Los cortes del abdomen muestran disminución difusa de la densidad del hígado y una imagen redondeada que puede corresponder a un quiste renal izquierdo, no completamente incluido en el estudio.
Impresión: Elementos sugerentes de una alteración difusa de la vía aérea de patrón obliterativo. Enfisema pulmonar de carácter leve. Esteatosis hepática difusa, imagen descrita en la fosa renal izquierda que podría corresponder a un quiste, se sugiere corroborar con ecografía.